Descripción de hallazgos:
Campo pulmonar derecho bien expandido. Neumotorax moderado izquierdo, que produce disminución de volumen del campo pulmonar ipsilateral. Bula subpleural izquierda de 12 mm en segmento anterior del lóbulo superior. Bronquiectasias con impactacion mucosa en lobulo inferior izquierdo. Áreas de enfisema paraseptal bilateral. Condensación basal izquierda. Derrame pleural izquierdo moderada cuantía .

Impresión:
Neumotorax izquierdo que produce disminución de volumen del campo pulmonar ipsilateral. Bula subpleural izquierda en el lóbulo superior. Condensación basal izquierda, asociado a derrame pleural.